Tomografía computada de tórax

Hallazgos:
Árbol traqueo-bronquial principal permeable. Engrosamiento bronquial difuso. Pulmones sin imágenes de condensación sospechosos. Opacidad en vidrio esmerilado segmentos basales posteriores de ambos lóbulos inferiores. Retículo subpleural en zonas dependientes de ambos campos pulmonares, mayor a derecha, sin cambios significativos. Moderado enfisema centrolobulillar y paraseptal de predominio en lóbulos superiores. Atelectasias subsegmentarias en lóbulo medio y bibasales, con leve ascenso del hemidiafragma izquierdo. No se observa derrame pleural. Pericardio sin alteraciones. Corazón de tamaño normal. Calcificaciones en vasos coronarios. Grandes vasos mediastínicos de calibre normales. Vena hemiácigos accesoria como variante anatómica. Tronco arterial pulmonar de 23 mm. No se identifican defectos de llene en el árbol arterial pulmonar evaluable en este estudio. Placas ateromatosas aórticas parcialmente calcificadas. Calcificaciones parietales en vasos supraaórticos. No se observan linfonodos mediastínicos mayores de 10 mm. Fractura de aspecto reciente del 6º arco costal anterolateral izquierdo. Cambios degenerativos multisegmentarios en columna.

Impresión:
Fractura de aspecto reciente del 6º arco costal izquierdo. Moderado enfisema pulmonar. Ateromatosis aortocoronaria y de vasos supraaórticos. Opacidades reticulares y en vidrio esmerilado en zonas dependiente de ambos campos pulmonares, que pudieran ser de origen hipoventilatorio.